Tomografía computada de tórax

Hallazgos:
Árbol tráqueo-bronquial principal permeable. Grandes vasos mediastínicos de trayecto y calibre normal. Persiste enfisema centrolobulillar apical bilateral. Masa del lóbulo inferior derecho ha aumentado de tamaño, de 3.3 cm a 4.0 cm. Los nódulos del lóbulo superior y del lóbulo inferior derecho han aumentado de tamaño. Persiste patrón reticular periferico bibasal, sin cambios. No se observa panalización ni áreas en vidrio esmerilado. No se observa derrame pleural. Engrosamiento de partes blandas rodeando el hilio pulmonar derecho, de mayor tamaño que en estudio previo. Ateromatosis calcica de la aorta. Corazón de tamaño normal.

Impresión:
Aumento del tamaño de la masa pulmonar del lóbulo inferior derecho, y de los nódulos del lóbulo superior derecho, respecto a examen previo, compatible con progresión de patología de base. Enfisema pulmonar. Ateromatosis calcica de la aorta.